TC de tórax
Hallazgos: Examen técnicamente limitado por artefacto de movimiento. En éstas condiciones: Árbol traqueo-bronquial principal permeable. Focos de relleno alveolar más evidentes en la base derecha, con imagen de “árbol en brote”. Atelectasia completa del lóbulo medio. Extenso enfisema pulmonar, con algunos quistes. Bronquiectasias cilíndricas bilaterales con engrosamiento peribronquial. Mínimo derrame pleural derecho. No se observa derrame pleural a izquierda ni nódulos sospechosos mayores de 3 mm. Corazón de tamaño normal. Calcificaciones aórticas, coronarias y de vasos supraaórticos. No se observan linfonodos mediastínicos aumentados de tamaño. Cambios degenerativos multisegmentarios de la columna dorsal. Nódulo tiroideo inferior izquierdo, con extensión a mediastino y calcificaciones.
Impresión: Focos de relleno alveolar basales derechos, de probable etiología inflamatoria - Infecciosa. Atelectasia del lóbulo medio. Extenso enfisema pulmonar. Bronquiectasias y engrosamiento peribronquial bilateral. Ateromatosis aortocoronaria y de vasos supraaórticos. Nódulo tiorideo, que se sugiere evaluar con ecografía.